Tomografía computada de tórax

Descripción de hallazgos:
Examen técnicamente adecuado, con buena opacificación de la arteria pulmonar y sus ramas. No se observan defectos de llene en el árbol arterial pulmonar compatibles con trombos. Tronco de la arteria pulmonar de calibre levemente aumentado, mide30 mm de diámetro. Severa Cardiomegalia, que compromete predominantemente ambas aurículas. Grandes vasos mediastínicos sin alteraciones. Se observan adenopatías mediastínicas prevasculares aumentados de tamaño, miden hasta 1,7 cm en su diámetro menor. Moderado derrame pleural bilateral. Árbol traqueo-bronquial principal permeable. Opacidades reticulares basales bilaterales, de predominio peribronquial y periférico. En el parénquima pulmonar se observa una tenue opacidad en vidrio esmerilado difuso, focos de relleno alveolar en lóbulo medio , língula y ambos lobulos inferiores, septos interlobulillares engrosados lisos y marcado engrosamiento del intersticio peribroncovascular de predominio perihiliar. Alambres de esternotomía indemnes y continuos.

Impresión diagnóstica:
Examen sin evidencias de tromboembolismo pulmonar. Signos de edema pulmonar asociado a aumento de tamaño de cavidades cardiacas Opacidades reticulares de predominio peribronquial y periférico que puede estar en el contexto de neumonía criptogenica rganizada. Derrame pleural bilateral.